Descripción de hallazgos: Tráquea y bronquios principales permeables. Grandes vasos de calibre conservado permeables. Ateromatosis cálcica de aorta. Persisten los múltiples nódulos sólidos distribuidos al azar, bilateral de hasta 10 mm., de similares tamaño y cantidad que en estudio previo. Masa de aspecto neoplásico en el lóbulo inferior izquierdo paramediastínico, de similar tamaño que en estudio previo. Cambios post-pleurodesis con lóculos superior e inferior sin cambios. No se observan linfonodos mediastínicos mayores a 10mm. Reservorio de quimioterapia en tejido celular subcutáneo en el tercio superior del hemitórax izquierdo, con catéter cuyo extremo distal se ubica en la vena braquiocefálica ipsilateral. IMRPESIÓN DIAGNÓSTICA: Control de ca pulmonar con compromiso difuso bilateral, sin cambios significativos con respecto a estudio previo. Pleurodesis izquierda con derrame loculado izquierdo sin cambios. Lóculo pleural superior izquierdo de similares caracteristicas que en examen de abril del 2012.